Descripción de hallazgos:
Tráquea y bronquios principales permeables. En el parénquima pulmonar se observa engrosamiento bronquial en el lóbulo superior e inferior izquierdo. Opacidades lineales de aspecto atelectásico basal bilateral. No se observan nódulos pulmonares. Superficies pleurales normales. Grandes vasos de configuración y calibre conservado. Ateromatosis aórtica. Corazón de tamaño normal. No se observa linfonodos hiliares o mediastínicos aumentados de tamaño. Glándulas supra renales sin alteración.

Impresión:
Leves cambios inflamatorios bronquiales en el pulmón izquierdo. Bandas atelectásicas basales. Ateromatosis aórtica.